TC de tórax
Hallazgos: Árbol traqueobronquial principal permeable. Discreto engrosamiento de las paredes bronquiales. Pulmones sin imágenes de condensación. Dos nódulos calcificados menores de 3 mm, de aspecto benigno. No se observa nódulos sospechosos. Áreas de enfisema centrolobulillar y paraseptal en ambos pulmones, moderado. Superficies pleurales y pericardio sin alteraciones. Corazón de tamaño normal. Aorta con placas cálcicas parietales. Grandes vasos mediastínicos de trayecto y calibre normales. No se observa linfonodos mediastínicos aumentado de tamaño. Esqueleto tóracica sin lesiones traumáticas ni infiltrativas evidentes.
Impresión: Sin evidencias de diseminación secundaria. Enfisema pulmonar moderado. Ateromatosis aórtica.